Hallazgos:
Vía aérea principal permeable, con leve aumento de tamaño de imagen nodular hipodensa en pared anterior del bronquio fuente derecho. Leve engrosamiento bronquial difuso. Persistencia de tejido con densidad de partes blandas subcarinal e hiliar derecho, de similar extensión. Aparición de foco de condensación en segmentos basales posterior y lateral del LII, con vidrio esmerilado circundante y discreta dilatación bronquiolar. Otros dos focos nodulares uno peribroncovascular en el segmento superior del mismo lóbulo, asociado a dilatación bronquiolar y otro periférico. Discretas opacidades en vidrio esmerilado apicales izquierdas y engrosamiento septal liso, sin cambios significativos. Atenuación en mosaico pulmonar bilateral, sin variaciones significativas. Atelectasia crónica parcial del lóbulo superior izquierdo, de similar extensión. Banda atelectásica basal derecha. No se observa derrame pleural. Corazón de tamaño normal. Leve derrame pericárdico. Grandes vasos mediastínicos permeables, de calibre normal. No se observa linfonodos aumentados de tamaño. No se identifica lesiones óseas traumáticas ni destructivas. Catéter venoso central derecho con extremo distal en unión cavo-atrial.

Impresión:
Focos de condensación en el LII, posiblemente de origen inflamatorio-infeccioso. Considerar etiología fúngica. Leve derrame pericárdico. Resto del estudio sin cambios significativos.